Hallazgos: Vía aérea central permeable. No se observa focos de condensación. Bandas atelectásicas subsegmentarias bibasales, mayores a izquierda. Superficies pleurales sin alteraciones. En particular ya no se identifica derrame pleural. Mínimo derrame pericárdico, con un espesor de 4 mm, sin cambios significativos. Corazón de tamaño normal. Grandes vasos mediastínicos de trayecto y calibre normales. Tronco de la arteria pulmonar de 26 mm. No se observa linfonodos mediastínicos aumentados de tamaño. Esqueleto torácico sin lesiones destructivas evidentes. Nódulos tiroideos bilaterales, el mayor de 10 mm en el lóbulo derecho, sin cambios.
Impresión diagnóstica: Mínimo derrame pericárdico. Resolución del derrame pleural bilateral. Nódulos tiroideos.